Descripción de hallazgos:
Árbol tráqueo-bronquial principal permeable. Grandes vasos mediastínicos de trayecto y calibre normal. Pulmones bien insuflados, sin sombras de condensación . Nódulo pulmonar calcificado de 3 mm de diámetro en el lobulo superior derecho, de aspecto benigno. No se observa derrame pleural. No se observa linfonodos mediastínicos aumentados de tamaño. Corazón de tamaño normal. Puentes coronarios Asas de alambre en relación a esternotomía media.

Impresión diagnóstica:
Examen sin hallazgos de diseminacion intratoracica de su enfermedad de base..